Tomografía computada de tórax

Hallazgos:
Árbol tráqueo-bronquial principal permeable. No se observa focos de condensación. Pequeño nódulo periférico de 4 mm en el segmento apical del lóbulo superior derecho (imagen 85). Nódulo sólido redondeado en el segmento lateral del lóbulo medio (imagen 151) de 4 mm. Grandes vasos mediastínicos de trayecto y calibre normal. Placas ateromatosas aórticas hipodensas, con escasas calcificaciones. Corazón de tamaño normal. Pericardio sin alteraciones. No se observa derrame pleural. No se observa adenopatías mediastínicas. Esqueleto torácico sin lesiones de aspecto agresivo. Mastectomía izquierda. Nódulo subcutáneo con densidad de partes blandas de 12 mm subyacente a la cicatriz quirúrgica, con leve retracción de la superficie cutánea, de significativo mayor tamaño al comparar con estudio previo disponible (previo 3 mm). Opacidad nodular de densidad partes blandas en la región retroareolar derecha de 24 mm, estable.

Impresión:
Nódulo subcutáneo mamario izquierdo, de significativo mayor tamaño que en examen previo, puede corresponder a una lesión neoplásica. Nódulo retroareolar derecho, estable. Pequeños nódulos pulmonares derechos de naturaleza indeterminada. Ateromatosis aórtica calcificada.